HALLAZGOS: Árbol traqueo-bronquial principal permeable. Pulmones sin imágenes de condensación ni nódulos. Superficies pleurales y pericardio sin alteraciones. Corazón de tamaño normal. Ateromatosis cálcica coronaria de la arteria descendente anterior y circunfleja. La medición del calcio coronario es de 212 UA (percentil 75-90). Grandes vasos mediastínicos de trayecto y calibre normales. No se identifican placas de ateroma en la aorta, No se observan linfonodos mediastínicos aumentados de tamaño. Esqueleto torácico sin lesiones traumáticas ni infiltrativas evidentes. Colelitiasis. Disminución difusa de la densidad del parénquima hepático compatible con infiltración grasa.
IMPRESIÓN: Ateromatosis coronaria. Colelitiasis Esteatosis hepática.